Tomografía computada de tórax

Descripción de hallazgos:
Árbol traqueo-bronquial principal permeable. Sin imágenes de condensación. Algunas opacidades reticulares en segmentos posteriores, que revierten en adquisiciones en prono. Algunas atelectasias subsegmentarias en la língula. Nódulo de 7 mm en el lóbulo superior derecho (imagen 74). Nódulo de 4 mm en el lóbulo inferior izquierdo (imagen 211). Además se observan otros nódulos pulmonares sólidos de 2, 3 mm en el segmento anterior del LSD (imágenes 71 a 75, serie 1)., y de 2 y 4 mm en el segmento lateral del lóbulo medio, adyacentes a la cisura menor (imagen 142). Superficies pleural y pericárdica sin alteraciones. Corazón de tamaño normal. Grandes vasos mediastínicos de calibre y trayecto normales. Algunas placas ateromatosas calcificadas en aorta y troncos supra-aórticos. No se observa linfonodos mediastínicos aumentados de tamaño. Lesión ósea lítica parcial de visible en la cabeza humeral derecha. Imágenes hipodensas inespecíficas de hasta 5 mm en los cuerpos vertebrales de T8 y T9. Lesión esclerótica en los elementos posteriores de T1.

Impresión:
Nódulos sólidos pulmonares derechos naturaleza indeterminada. Lesión lítica de la cabeza humeral derecha parcialmente visible en este estudio. Ateromatosis aórtica.